Tomografía computada de tórax

Descripción de hallazgos:
Tráquea y bronquios permeables, de calibre conservado. Parénquima pulmonar de estructura normal, sin focos de condensación ni nódulos. Escasas opacidades en vidrio esmerilado peribronquiales en lóbulo superior derecho posiblemente de origen inflamatorio. Grandes vasos de trayecto y calibre conservado. Placa de ateroma en la pared aórtico y tronco supraaórticos. Corazón de tamaño normal. Pericardio sin alteraciones. Linfonodos hiliares y mediastínicos de tamaño normal.

Impresión:
Escasas opacidades en vidrio esmerilado en el lóbulo superior derecho inespecíficas, posiblemente inflamatorias. Ateroesclerosis aórtica y de troncos supra-aórticos.